INFORME DE TC DE TÓRAX

HALLAZGOS:
Árbol tráqueo-bronquial principal permeable, con pequeño divertículo traqueal a nivel de T2. Grandes vasos mediastínicos de trayecto normal. Aorta ascendente de diámetro aumentado, midiendo hasta 5.1 cm, sin cambios respecto a examen previo. Pulmones bien insuflados, sin imágenes de condensación. Se observan 2 nódulos sólidos de 3mm en segmentos basal posterior y lateral de LII, sin cambios significativos respecto de examen previo. No se observa derrame pleural. No se observa linfonodos mediastínicos aumentados de tamaño. Corazón de tamaño normal. Reservorio de quimioterapia superficial al pectoral mayor izquierdo, con extremo distal de catéter en aurícula derecha. Elementos de sutura en tercio distal de esófago.

IMPRESIÓN:
Pequeños nódulos de aspecto indeterminado sin cambios respecto a examen previo. Aneurisma de aorta ascendente, estable. Divertículo traqueal